Descripción de hallazgos: Vía aérea central permeable. No se observan imágenes de condensación en el parénquima pulmonar. Opacidades reticulares intralobulillares e interlobulillares, bibasales asociadas a bronquiectasias por tracción, con escasos focos de vidrio esmerilado, sin panalización ni pérdida de volumen. Pequeño nódulo pulmonar de 4 mm en segmento anterior del LSD. No se observa derrame pleural. Grandes vasos mediastínicos de trayecto y calibre normal. Tronco de arteria pulmonar de diámetro límite (31 mm). Ateromatosis cálcica en arco aórtico. Corazón de tamaño normal. No se observa derrame pericardico. Linfonodos mediastínicos menores de 10 mm, de aspecto reactivos.
Impresión: Los hallazgos descritos en ambas bases son sugerentes de enfermedad intersticial difusa en etapa inicial, con algunos signos de fibrosis. Pequeño nódulo pulmonar en LSD de naturaleza indeterminada. Ateromatosis cálcica en arco aórtico.